Hallazgos:
Persiste sin cambios significativos la gran masa neoplásica de densidad partes blandas en el mediastino prevascular. Esta masa envuelve y comprime la vena cava superior produciendo una falta de representación con oclusión de su lumen. Asimismo se observan signos de oclusión del tronco venoso izquierdo, vena innominada derecha, y del cayado de la vena ácigos. Envuelve en más de 180° el arco aórtico, el tronco la arteria pulmonar, la arteria vertebral izquierda, la arteria braquiocefálica derecha y la arteria pulmonar derecha, sin producir estenosis de estructuras arteriales. La masa descrita hacia inferior contacta el aspecto superior del pericardio y hacia anterior contacta el esternón, sin un claro plano de clivaje con estas estructuras. Persisten sin cambios el pequeño defecto de llene parcial y periférico en el segmento mediastínico de la arteria pulmonar izquierda, de aproximadamente 4 mm, con aspecto pequeño foco de invasión tumoral. No han aparecido defectos de llene en el árbol arterial compatibles con tromboembolismo. Aorta de calibre conservado. Tronco de la arteria pulmonar mide de 24 mm de diámetro. Se observan oclusión por posible invasión tumoral de la vena pulmonar superior izquierda, con signos de edema intersticial en lóbulo superior izquierdo. No se identifican signos sobrecarga ventricular derecha. Cámaras cardiacas de tamaño conservado, con relación VD/VI < 1. Los vasos cervicales arteriales y venosos se encuentran permeables. Dilatación por colaterales del sistema venoso cervical superficial. Flujo colateral hacia la vena ácigos - Vena renal izquierda - Vena cava inferior. Se ha instalado un catéter epicutáneo izquierdo con su extremo distal en la unión cavo atrial superior, en segmento permeable, dicho catéter franquea los segmentos ocluidas del tronco venoso izquierdo y la vena cava superior. Adenopatía hiliar derecha de 17 mm y en la cadena mamaria derecha de hasta 8 mm, sin cambios. No se observa derrame pleural. Tráquea y bronquios principales permeables. No se indentifican imágenes de condensación. Nódulo pulmonar sólido de 8 mm, cisural, en el segmento anterior de la língula (imagen 119). No han aparecido nódulos de aspecto sospechoso. Esqueleto torácico sin lesiones traumáticas ni destructivas evidentes.

Impresión:
Gran masa neoplásica en el mediastino anterior, conocida, que envuelve y comprime estructuras vasculares mediastínicas según lo descrito. Oclusión venosa que impresiona por invasión tumoral de la vena cava superior, ambos troncos venosos braquiocefálicos, y el cayado de la vena ácigos. Pequeño foco de invasión tumoral de la arteria pulmonar izquierda. Oclusión por invasión tumoral de la vena pulmonar superior izquierda, edema del lóbulo correspondiente. Nódulo pulmonar sólido en la língula, indeterminado.